Hallazgos: Árbol traqueo-bronquial principal permeable, con engrosamiento parietal difuso. No se identifica focos de condensación ni neumotórax. Bandas atelectásicas basales a derecha. Moderado derrame pleural derecho, con contornos convexos en la región medial del lóbulo inferior. Derrame pleural laminar izquierdo. Grandes vasos mediastínicos de trayecto y calibre normales, con algunas placas ateromatosas del arco aórtico y ramas supra aórticas. Se instalado un catéter de quimioterapia con reservorio con su extremo distal en vena cava superior. Pequeño trombo adyacente al catéter en la vena yugular interna derecha. Corazón de tamaño normal, calcificaciones coronarias. Adenopatías confluentes subcarinales que miden hasta 20 mm de diámetro menor, sin determinarse un plano de clivaje entre éstas y la pared del esófago. Ha aparecido una adenopatía paratraqueal inferior derecha, de 14 mm de diámetro menor y otra paracardíaca derecha de 6 mm. Prótesis esofágica, impresiona bien posicionada, con extremos en esófago medio a nivel de la carina y en el lumen gástrico, en la región cardial. No se identifica colecciones mediastínicas ni neumomediastino. Conglomerado adenopático en el ligamento gastrohepático, de mayor tamaño que en estudio previo. Han aparecido múltiples lesiones focales hepáticas con aspecto de implantes secundarios. Aumento de grosor de la glándula suprarrenal izquierda. En el estudio con ventana ósea no se identifica lesiones destructivas torácicas. Secuelas de fracturas costales derechas.
Impresión: Control de prótesis esofágica, sin signos de perforación. Aparición de derrame pleural derecho moderado, con algunos signos de loculación. Mayor tamaño y número de adenopatías mediastínicas. Pequeño trombo asociado a catéter de quimioterapia en vena yugular interna derecha. Ateromatosis aortocoronaria. Aparición de múltiples implantes secundarios hepáticos y aumento de tamaño de las adenopatías abdominales.